Tomografía computada de tórax

Descripción de hallazgos:
Desviación de la tráquea a derecha. Cicatriz parenquimatosa apical en el lóbulo superior izquierdo. Dilatación del árbol traqueo bronquial principal, asociado a bronquiectasias, mayores en lóbulos superiores. Múltiples focos de condensación bilaterales, de mayor tamaño y cantidad a derecha, asociado a opacidades en vidrio esmerilado de distribución peribroncovascular. Pericardio y superficies pleurales significativas sin alteraciones significativas. Corazón de tamaño conservado Vasos mediastínicos de trayecto normal, Aorta presenta algunas placas ateromatosas calcificadas. Se identifican linfonodos mediastínicos levemente aumentados de tamaño. No se identifican lesiones óseas destructivas. Espondilosis dorsal.

Impresión diagnóstica:
Múltiples focos de condensación bilateral, con características de neumonía multilobar. Múltiples bronquiectasias, mayores lóbulos superiores . Dilatación traqueobronquial.